Tomografía computada de tórax
Descripción de hallazgos: Árbol tráqueo-bronquial principal permeable. Grandes vasos mediastínicos de trayecto y calibre normal. Pulmones insuflados, sin imágenes de condensación ni nódulos. Bandas atelectásicas subsegmentarias bibasales. Leve derrame pleural derecho. No se observa derrame pleural a izquierda. No se observa linfonodos mediastínicos aumentados de tamaño. Corazón de tamaño normal. No se observa derrame pericárdico.
Impresión: Bandas atelectásicas subsegmentarias bibasales. Leve derrame pleural derecho